TC de tórax
Hallazgos: Vía aérea principal permeable. Leve engrosamiento de las paredes bronquiales, menor respecto al previo. Resolución de las impactaciones mucosas. Moderado enfisema centroacinar, de mayor cuantía. Nódulo sólido de bordes definidos y con gruesas calcificaciones en el segmento anterior del LSI que mide 17 x 10 mm, sin cambios significativos. No se observa focos de condensación ni nódulos sospechosos. Superficies pleurales sin alteraciones. Corazón de tamaño normal. Calcificaciones coronarias. Pericardio fino. Dilatación de la aorta ascendente hasta 44 mm. Tronco de la arteria pulmonar de calibre normal. Placas de ateromas calcificadas en la pared de la aorta y troncos supraaórticos. No se observa adenopatías mediastínicas. Nódulo exofítico tiroideo izquierdo de 9 mm. Pequeña hernia hiatal no complicada. Pequeña hernia de Bochdalek derecha no complicada. No se observa lesiones óseas de aspecto agresivo. Cambios degenerativos multisegmentarios de la columna dorsal.
Impresión: Progresión del enfisema pulmonar, actualmente moderado. Disminución de los signos inflamatorios de la vía aérea. Nódulo pulmonar izquierdo sin variaciones significativas, benigno. Dilatación de la aorta ascendente. Ateromatosis aortocoronaria y supraaórtica. Nódulo tiroideo izquierdo. Pequeña hernia hiatal.